Tomografía computada de tórax

Descripción de hallazgos:
Examen técnicamente adecuado, con buena opacificación de la arteria pulmonar y sus ramas. El examen muestra repermeabilización completa de las arterias pulmonares que presentaban trombos agudos en examen previo, de forma bilateral, no se visualizan defecto de llene actualmente. Tronco de la arteria pulmonar de 27 mm de diámetro. Cámaras cardiacas de tamaño conservado, con relación VD/VI < 1. Pericardio sin alteraciones. Grandes vasos mediastínicos de trayecto y calibre conservados. No se observan linfonodos mediastínicos aumentados de tamaño. Superficies pleurales sin alteraciones. Vía aérea principal permeable. Pulmones sin imágenes de condensación ni nódulos sospechosos. Esqueleto torácico sin lesiones destructivas o infiltrativas evidentes. Pequeño foco esclerótico en el arco anterior de la segunda costilla izquierda, sin cambios respecto a estudio previo. Cambios degenerativos en columna dorsal.

Impresión diagnóstica:
Examen sin hallazgos de tromboembolismo pulmonar.